Tomografía computada de tórax
Hallazgos: Se obtuvo buena representación del tronco y las ramas de la arteria pulmonar. Arteria pulmonar y sus ramas lobares y segmentarias permeables, de calibre y trayecto conservados, sin imágenes intraluminales sugerentes de trombos. Calibre del tronco de la arteria pulmonar alcanza 33 cm. sugerente de hipertensión pulmonar. La relación entre el diámetro del ventrículo derecho y el ventrículo izquierdo es menor a 1. No se observa derrame pericárdico. Leve derrame pleural a izquierda. Clip quirúrgico en relación a amputación del bronquio del lóbulo superior izquierdo. El parénquima pulmonar presenta un patrón de vidrio esmerilado difuso bilateral y nódulos centrolobulillares, algunos de ellos en configuración en árbol en brote. En segmentos basales posteriores de los lóbulos inferiores, se observan áreas de panalización o enfisema asociado a fibrosis. Áreas de engrosamiento intralobulillar de predominio periférico, bilateral, asociado a bronquiolectasias por tracción. Adenopatias pretraqueales a derecha.
Impresión: Examen negativo para TEP. Enfermedad pulmonar difusa, con elementos de fibrosis, sin atributos de especificidad (patrón no típico de UIP). Los hallazgos descritos a nivel del parénquima pulmonar plantean un origen infeccioso como primera probabilidad. Se sugiere correlacionar con antecedentes clínicos. Hallazgos radiológicos de hipertensión pulmonar.